DESCRIPCIÓN DE HALLAZGOS:
Pulmones poco insuflados. Tráquea y bronquios principales permeables. No se identifican colecciones definidas ni burbujas aéreas adyacentes a la tráquea. Aumento de volumen y atenuación, con discreto efecto de masa, de las partes blandas de la región cervical baja a derecha, sin identificar colecciones propiamente tales. Estos cambios se extienden levemente hacia el aspecto posterolateral derecho de la tráquea hasta el nivel de su bifurcación. Tampoco en mediastino se observan colecciones, compresión de la vía aérea ni signos de neumomediastino. Cambios de aspecto inflamatorio de las partes blandas de la pared torácica anterior y lateral derecha, con discreto enfisema y pequeñas colecciones en el espesor del celular subcutáneo, que impresionan en trayecto residual post retiro del acceso venoso tunelizado. Signos de trombosis venosa crónica de las ambas yugulares y del tronco venoso braquiocefálico, con presencia de moderada circulación colateral en pared torácica anterior izquierda y mediastino. Catéter venoso de hemodiálisis ingresando por confluencia yugulo subclavia derecha, con extremo distal insinuado en vena cava inferior. No se identifican imágenes de condensación ni nódulos pulmonares sospechosos mayores 5 mm. Tenues opacidades en vidrio esmerilado difusas, que pueden ser origen congestivo. Trazas de enfisema centroacinar. Aorta torácica de calibre normal. Placas ateromatosas calcificadas en aorta y vasos supraaórticos. Tronco arterial pulmonar de calibre normal. Corazón de tamaño normal. Calcificaciones coronarias. No se observa derrame pericárdico significativo ni pleural. Linfonodos mediastínicos menores de 10mm. Algunas adenopatías axilares derechas de hasta 13 mm. Esqueleto torácico sin lesiones infiltrativas evidentes.

IMPRESIÓN:
Aumento volumen y densidad partes blandas la región cervical inferior derecha con leve extensión a mediastino anterior, probablemente en contexto postraumático dado antecedentes. Cambios de aspecto inflamatorio de las partes blandas de la pared torácica anterior y lateral derecha del tórax. Trombosis crónica de venas yugulares y tronco venoso braquiocefálico. Signos de congestión pulmonar. Ateromatosis aortocoronaria. Adenopatías axilares derechas, posiblemente reactivas.